TC de tórax

Hallazgos:
Árbol traqueobronquial principal permeable. Disminución de volumen del pulmón derecho, en relación a antecedente quirúrgico de lobectomía superior derecha, caracterizada por presencia de material de sutura a este nivel con desviación de las estructuras mediastínicas ipsilaterales y cambios postquirúrgicos en pared torácica. Foco de condensación nodular en relación al muñón bronquial, comprometiendo la región medial del lóbulo inferior derecho y parte de la región central del segmento lateral del lóbulo medio, presenta áreas hipodensas en su interior, se extiende al mediastino, contactando la pared lateral derecha del esófago. Este foco además se asocia a leve engrosamiento de la pared del bronquio fuente derecho y a obstrucción de los bronquios del segmento lateral del lóbulo medio; contacta las estructuras broncovasculares sin comprometerlas y presenta un plano de clivaje adiposo con el cuerpo vertebral adyacente. Nódulos pulmonares sólidos de distribución aleatoria en el pulmón derecho, el de mayor tamaño mide 6 mm (imagen 72). Opacidades reticulares finas y en vidrio esmerilado en la periferia de los lóbulos inferiores, mayor a izquierda. Imágenes aisladas enfisema centrolobulillar. No se observa derrame pleural. Pericardio sin alteraciones. Corazón aumentado de tamaño a expensas de la aurícula izquierda Grandes vasos mediastínicos de trayecto y calibre normales. Tortuosidad de las arterias carótidas y de la aorta descendente. Ateromatosis cálcica aórtica, de los vasos supraaórticos y coronaria. No se observa linfonodos mediastínicos aumentados de tamaño Esqueleto torácico sin lesiones traumáticas ni infiltrativas evidentes. Barras y tornillos de osteosíntesis en columna dorsolumbar. Engrosamiento concéntrico parietal de la vía aérea superior a nivel de la laringe, con obliteración del lumen y presencia de esclerosis de los cartílagos aritenoides, en una longitud aproximada de 20 mm.

Impresión:
Control de cáncer pulmonar operado. Foco de condensación en el LID, en relación al muñón bronquial, sugerente de recidiva. Nódulos pulmonares derechos sospechosos de diseminación secundaria. Escasos cambios fibróticos pulmonares bibasales, mayor a izquierda. Ateromatosis aortocoronaria. Cardiomegalia, con dilatación de aurícula izquierda. Engrosamiento parietal de la vía aérea superior, que puede ser secuelar o neoplásico. Se sugiere estudio dirigido.